TC de tórax

Descripción de hallazgos:
Vía aérea central permeable. Persisten dos nódulos en vidrio esmerilado en el lóbulo superior derecho similar tamaño y morfología. Nódulo sólido de 4 mm en el segmento basal posterior y otro de 2 mm en el segmento superior del lóbulo inferior derecho, ambos sin cambios. No han aparecido nuevos nódulos. Moderado enfisema centroacinar parcialmente confluente estable. Superficies pleurales y pericardio sin alteraciones. Corazón de tamaño normal. Calcificaciones coronarias. Persiste el nódulo hipodenso parcialmente calcificado adyacente a la pared anterior del la aurícula izquierda, sin cambios. Grandes vasos mediastínicos de trayecto calibre normal. Ateromatosis cálcica parietal aórtica y supraaórtica. Catéter de quimioterapia en tejido celular subcutáneo prepectoral derecho con extremo distal en unión cavo atrial. No se observan adenopatías hiliares ni mediastínicas. Linfonodos epipericárdicos sin cambios. Tiroides prominente con múltiples nódulos hipodensos algunos de ellos con pequeñas calcificaciones de hasta 6 mm a derecha, estables. No se observa lesiones óseas de aspecto agresivo.

Impresión:
Estabilidad de los nódulos en vidrio esmerilado y sólidos a derecha. Nódulo parcialmente calcificado atrial izquierdo sin cambios. Resto del estudio sin variaciones significativas que consignar.